Tomografía computada de tórax

Hallazgos:
Árbol tráqueo-bronquial principal con algunas secreciones no impactadas, permeables. Engrosamiento bronquial bilateral. Nódulos subpleurales de hasta 3 mm permanecen estables en morfología y tamaño (imagen 99, 106, 122, 213) no se observan nuevos nódulos. No se observa focos de condensación. Superficies pleurales y pericardio sin alteraciones. Corazón de tamaño normal. Grandes vasos mediastínicos de calibre y trayecto habituales. No se observa linfonodos hiliares ni mediastínicos mayores a 10 mm. Esqueleto torácico sin lesiones destructivas. Tiroides de características habituales.

Impresión:
Nódulos pulmonares de aspecto benigno, estables respecto a controles previos.